Informe de TC de tórax
Hallazgos: Árbol tráqueo-bronquial principal permeable. Grandes vasos mediastínicos de trayecto y calibre normal. Nódulo de sólido de 5 mm en el segmento posterior del LSD (imagen 51), sin cambios de tamaño en relación a imágenes anteriores. Área de disminución de la atenuación bien definidas, en el segmento basal medial del lóbulo inferior derecho y en segmento lingular inferior izquierdo con disminución del numero y calibre de sus vasos, sin evidencias de atrapamiento aéreo en espiración. No se aprecian focos de condensación ni derrame pleural. No se observa adenopatías mediastínicas. Corazón de tamaño normal. No se aprecian lesiones óseas traumáticas o destructivas en esqueleto toráxico.
Impresión diagnóstica: Nódulo sólido en lóbulo superior derecho de naturaleza indeterminada, sin cambios en relación a control previo. Focos de disminución de la atenuación pulmonar que puede estar en relación a enfermedad vascular pulmonar.